Hallazgos: Voluminosas adenopatías conformando conglomerados en la región supraclavicular y triángulo posterior izquierdo, supraclavicular derecha, las cuales miden hasta 1,7 cm en su diámetro menor, adenopatías paratraqueales superiores derechas conformando un conglomerado de aproximadamente 2,3 cm., adenopatías supraaórticas y prevasculares, estas últimas con área hipodensa que sugiere necrosis, reemplazando la imagen del timo. Adenopatías paratraqueales inferiores y subcarinales. La aorta y la arteria pulmonar son de calibre normal. No observo adenopatías axilares. La tráquea y vía aérea central son permeables, los pulmones bien expandidos presentan opacidad en límites normales, sin masas ni nódulos, tampoco compromiso intersticial. No observo lesiones óseas significativas. Vena cava superior, y ambos ejes yúgulo-subclavios permeables.
Impresión: Abundantes adenopatías supraclaviculares y mediastínicas bilaterales.